Descripción de hallazgos: Se logra adecuado contraste a nivel de aorta, arteria pulmonar y ramas segmentarias. Aorta de calibre conservado, sin defectos luminales sugerentes de flaps, presenta múltiples placas de ateroma calcificado en cayado y aorta descendente Arteria pulmonar a nivel de la bifurcación aumentada de calibre, mide hasta 35 mm. No se observan defectos de llene sugerentes de trombos. Corazón aumentado de tamaño, sin desviación de septo y con relación VD/VI menor a 1. Árbol tráqueo-bronquial principal permeable. Grandes vasos mediastínicos de trayecto y calibre normal. Pulmones regularmente insuflados. Engrosamiento septal basal bilateral. Se observa derrame pleural bibasal de mayor cuantía a derecha No se observa linfonodos mediastínicos aumentados de tamaño.
Impresión: Examen negativo disección aortica. Corazón aumentado de tamaño. Aumento de calibre del tronco de la arteria pulmonar. Hallazgos sugerentes de congestión vascular pulmonar. Derrame pleural bilateral leve. Ateromatosis aortica.